TOMOGRAFÍA COMPUTADA DE TÓRAX
HALLAZGOS: Árbol tráqueo-bronquial principal permeable. No se observa focos de condensación. Algunos nódulos calcificados, el mayor de ellos en el segmento superior del lóbulo inferior derecho, de 5 mm (imagen 147), benignos. Atelectasias subsegmentarias en el lóbulo superior derecho, lingulares y bibasales. Áreas de engrosamiento de la superficie pleural y cisural a derecha con algunas imágenes hiperdensas. Superficie pleural izquierda y pericardio sin alteraciones. No se identifica derrame pleural. Corazón de tamaño normal. Grandes vasos mediastínicos de trayecto y calibre normal. No se observa linfonodos mediastínicos aumentados de tamaño. Corazón de tamaño normal. No se identifica lesiones óseas traumáticas. Imagen densa con centro hipodenso de 6 mm, en el aspecto anterior del octavo arco costal izquierdo. Área esclerótica mal delimitada en porción lateral derecha del cuerpo vertebral D3, ya presente en estudio previo.
IMPRESIÓN DIAGNÓSTICA: Engrosamiento pleural y cisural a derecha con algunas áreas más densas, impresiona como cambios post pleurodesis. No se demostró lesión traumática complicada torácica.